Hallazgos: Árbol traqueo-bronquial principal permeable. Pulmones sin imágenes de condensación ni nódulos mayores de 5 mm. Bandas atelectásicas del segmento apical del LSD y del LM asociadas a algunas bronquiectasias y bronquiolectasias. Superficies pleurales y pericardio sin alteraciones. Corazón de tamaño normal. Calcificaciones coronarias. Grandes vasos mediastínicos de trayecto y calibre normal. No se observa linfonodos mediastínicos mayores de 10 mm. Fractura consolidada del aspecto anterior del 5to arco costal derecho. Resto del esqueleto torácico sin lesiones traumáticas ni infiltrativas.
Impresión: Pequeñas bronquiolectasias y bandas atelectásicas derechas.